Hallazgos: Árbol traqueo-bronquial principal permeable. Engrosamiento difuso de las paredes bronquiales. Pulmones sin imágenes de condensación. Discreto engrosamiento septal difuso, inespecífico. Actualmente no es visible el nódulo del lóbulo superior derecho antes descrito. No se observa nódulos sospechosos. Mínimo enfisema paraseptal en lóbulos superiores. Superficies pleurales y pericardio sin alteraciones. Corazón de tamaño normal. Grandes vasos mediastínicos de trayecto y diámetro normales. No se observa linfonodos mediastínicos aumentados de tamaño. Esqueleto torácico sin lesiones traumáticas ni infiltrativas evidentes.
Impresión diagnóstica: Desaparición del nódulo pulmonar derecho. Mínimo enfisema pulmonar.